TC de tórax

Descripción de hallazgos:
Árbol traqueo bronquial principal permeable. Se identifica un nódulo sólido en el segmento basal lateral del lóbulo inferior derecho (imagen 134), sin cambios, de 8 mm de diámetro mayor. No se observan nuevos nódulos. Corazón de tamaño normal. No se observa derrame pericárdico. Grandes vasos mediastínicos de trayecto y calibre normal. No se observa engrosamiento ni derrame pleural. Catéter de reservorio pectoral izquierdo en su extremo distal en vena cava superior. Ha aumentado de tamaño de los mediastínicos paraaórticos, su aórticos y en hiliares izquierdos p.ej. uno de ellos que medía 3 mm, mide 6 mm. También se observan ganglios cervicales inferiores aumentado de tamaño. P.ej. una que medía 3 mm, actualmente mide 7 mm. Se identifican numerosos focos nodulares escleróticos en cuerpos vertebrales de T1 a T12, que no estaban presentes en el estudio anterior y, que pueden corresponder a implantes secundarios. Lesiones escleróticas en los arcos costales anteriores de la sexta, séptima y octava costilla izquierda y octava costilla derecha, no visibles en examen previo.

Impresión:
Adenopatías mediastínicas, hiliares izquierdas y cervicales inferiores izquierdas. Lesiones óseas escleróticas, que no estaban presentes en el estudio anterior, y que pueden corresponder a implantes secundarios. Nódulo pulmonar derecho, sin cambios.